TC de tórax
Descripción de hallazgos: Examen técnicamente adecuado, presenta buena opacificación de la arteria pulmonar y sus ramas. No se observan defectos de llenado endovascular en el árbol arterial pulmonar sugerente de trombos. El tronco de la arteria pulmonar mide 24 mm de diámetro. Relación VD-VI < a 1. Grandes vasos mediastínicos de trayecto y calibre normales. Placas de ateroma calcificadas en el arco y aorta descendente torácica. Adenopatías paratraqueales inferiores de hasta 12 mm y retrocrurales. Corazón de tamaño normal. Pericardio sin alteraciones. Signos de neumonectomía derecha, con disminución de volumen de este hemitórax y ocupación por contenido líquido. La superficie pleural se observa engrosada en forma difusa y homogénea. En la base derecha, en íntimo contacto con el esófago distal, se observa una masa de 67 x 27, mm con densidad de partes blandas, que realza en fase contrastada, y que se extiende hacia la cavidad abdominal, infiltrando el pilar derecho del diafragma y el segmento hepático VII. Engrosamiento pleural nodular a izquierda, asociado a leve derrame pleural . Bandas atelectásicas basales izquierdas. Vía aérea central permeable. No se observa imágenes de condensación, nódulos, ni neumotórax. Masa con densidad de partes blandas, captante de contraste en el plano muscular de la pared costal lateral derecha.
Impresión diagnóstica: Examen sin evidencias de tromboembolismo pulmonar. Engrosamiento nodular pleural izquierdo asociado a leve derrame pleural. Masa tóraco abdominal, con infiltración hepática , y de la pared costal derecha, compatibles con disseminación local e implante secundario respectivamente. Adenopatías mediastínicas y retrocrurales derechas. Signos de neumonectomía derecha. Ateromatosis aórtica.